Descripción de hallazgos: Vía aérea central permeable, con algunas secreciones en el lumen de la tráquea. Engrosamiento bilateral de las paredes bronquiales. No se observa focos de condensación ni derrame pleural. Fenómenos atelectásicos en língula y lóbulos inferiores. Pequeño foco de enfisema paraseptal en el lóbulo superior derecho. Nódulo pulmonar de 4 mm en segmento basal anterior del lóbulo inferior derecho. Grandes vasos mediastínicos de trayecto y calibre conservados, con placas de ateroma calcificadas parietales aórticas y en troncos supraaórticos, que comprometen levemente la raíz de la aorta. Corazón de tamaño conservado, extensas calcificaciones en arterias coronarias. No se observa derrame pericárdico. Linfonodos mediastínicos de aspecto normal. Esqueleto torácico sin lesiones destructivas.
Impresión diagnóstica: Ateromatosis aórtica y de troncos supraaórticos, con compromiso de la raíz aórtica. Extensa ateromatosis coronaria.